Hallazgos:
Examen limitado por artefacto de movimiento. Árbol traqueo-bronquial principal permeable. No se observan imágenes de condensación. Enfisema pulmonar de predominio centrolobulillar. Bronquiectasias varicosas de predominio en ambos lóbulos superiores, lóbulo medio y língula, asociado a disminución de volumen y tractos parenquimatosos fibrosos cicatriciales. Nódulos parenquimatosos de 8 y 4 mm en el segmento anterior del lóbulo superior derecho (imágenes 67 y 71) Superficies pleurales y pericardio sin alteraciones. Corazón de tamaño normal. Calcificaciones coronarias. Grandes vasos mediastínicos de trayecto y calibre normales. Ateromatosis cálcica aórtica. No se observan linfonodos mediastínicos aumentados de tamaño. Esqueleto torácico sin lesiones traumáticas ni infiltrativas evidentes.

Impresión:
Enfisema pulmonar difuso. Bronquiectasias en ambos ápices pulmonares, lóbulo medio y língula, asociado a disminución de volumen y tractos fibrosos cicatriciales. Presentan escaso contenido mucoso de predominio basal bilateral. Nódulos pulmonares derechos. Ateromatosis aorto-coronaria.